TC de tórax
Hallazgos: Artefacto de movimiento respiratorio. Vía aérea principal permeable. Engrosamiento bronquial difuso. Persisten las imágenes de impactaciones mucosas de la vía aérea distal así como escasas opacidades centrolobulillares en vidrio esmerilado. Trazas de enfisema. No se observa nódulos de carácter sospechoso ni focos de condensación. Persiste tenue patrón de atenuación en mosaico. Cambios postquirúrgicos lóbulo medio. Quiste aéreo de pared fina basal izquierdo de 19 mm, sin cambios. No se observa derrame pleural ni pericárdico. Grandes vasos mediastínicos de calibre conservado. Calcificaciones parietales aórticas. Corazón de tamaño normal. Calcificaciones en el plano mitral y en coronarias. No se observa adenopatías mediastínicas. Pequeño linfonodo paracardíaco derecho de 4 mm, sin cambios. Glándula tiroides de aspecto heterogéneo, sin variación. Esqueleto torácico sin lesiones destructivas evidentes. Cambios degenerativos dorsolumbares. Nódulo mamario subareolar izquierdo de 8 mm, que no ha variado. Signos de daño hepático crónico.
Impresión: Signos de compromiso inflamatorio de la vía aérea pequeña, sin cambios significativos. Ateromatosis aortocoronaria.